Hallazgos: Vía aérea central permeable. Parénquima pulmonar poco insuflado, Leve engrosamiento septal de predominio basal. Trazas de enfisema. Nódulos en vidrio esmerilado puro de hasta 8 mm en lóbulo inferior izquierdo (imagen 171, 209). No observo derrame pleural ni pericárdico. Corazón de tamaño levemente aumentado. Crecimiento de aurícula izquierda. Calcificación coronaria leve. No observo linfonodos mediastínicos mayores de 10 mm.
Impresión diagnóstica: Cardiomegalia. Leve ateromatosis cálcica aórtica y coronaria. Nódulos pulmonares de naturaleza indeterminada.